Tomografía computada de tórax

Descripción de hallazgos:
Vía aérea central permeable. En el segmento superior del lóbulo inferior derecho se identifica un nódulo sólido de bordes bien definidos de 18 mm, con gruesas calcificaciones periféricas en su espesor, sin realce tras la administración del medio de contraste. Determina retracción del parénquima circundante. Pequeños nódulos calcificados bilaterales, el mayor de ellos ubicado en el en segmento ápico posterior de lóbulo superior izquierdo (imagen 54, serie 3), que determina discreta retracción parenquimatosa. No se observa derrame pleural. Grandes vasos mediastínicos de calibre y trayecto conservados. Corazón de tamaño normal. No se reconoce derrame pericárdico. No se identifica adenopatías mediastínicas. Esqueleto sin lesiones traumáticas o infiltrativas. Dos lesiones focales hipodensas en el lóbulo hepático izquierdo de hasta 10 mm. Adenopatías retroperitoneales de hasta 11 mm en el eje menor.

Impresión:
Nódulos pulmonares bilaterales calcificados. Adenopatías retroperitoneales.